TC de tórax

Descripción de hallazgos:
Examen técnicamente adecuado, con buena opacificación de la arteria pulmonar y sus ramas. No se observan defectos de llene en el árbol arterial pulmonar compatibles con trombos. Tronco de la arteria pulmonar de 29 mm de diámetro. Cámaras cardiacas de tamaño conservado, con relación VD/VI < 1. Grandes vasos mediastínicos sin alteraciones. No se observan linfonodos mediastínicos aumentados de tamaño. Leve derrame pleural bilateral asociado a atelectasias adyacentes. Opacidades em banda de aspecto atelectásico bibasales. No se observan focos de condensación. Árbol traqueo-bronquial principal permeable. Esqueleto torácico sin lesiones traumáticas ni infiltrativas evidentes.

Impresión:
Examen sin evidencias de tromboembolismo pulmonar. Leve derrame pleural bilateral asociado a atelectasias bibasales.